INFORME DE TC DE TÓRAX
HALLAZGOS: Adecuada opacificación de la arteria pulmonar y sus ramas. Se observa un defecto de llene a nivel de las arterias para los segmentos apical y basal anterior del lóbulo pulmonar derecho. No se observa otros defectos de llene. Arteria pulmonar de 20 mm de diámetro. La relación VD/VI es menor a uno. Silueta cardiaca de tamaño normal. No se observan adenopatías mediastínicas. En el parénquima pulmonar se observa dos opacidades a nivel basal del lóbulo inferior derecho compatibles con infartos pulmonares.
IMPRESIÓN: Tromboembolismo pulmonar segmentario derecho sin signos de sobrecarga derecha. Opacidades basales derechas compatibles con infartos pulmonares.